Descripción de hallazgos: Tubo traqueal bien situado. Signos de enfermedad pulmonar intersticial fibrosa de predominio basal bilateral. Extensos focos de relleno alveolar bilateral mayor en las regiones basales y que comprometen también el lóbulo superior derecho. No se observa derrame pleural. Aumento de calibre del tronco en arteria pulmonar, mide 36 mm. Vía venosa con extremo en vena cava superior. Corazón de tamaño normal. Mínimo derrame pericárdico. Linfonodos mediastínicos aumentados de tamaño, de hasta 13 mm. Hernia hiatal por deslizamiento. No se observan lesiones óseas destructivas. Sonda enteral avanzada a abdomen. Aumento de la densidad del tejido adiposo subcutáneo de la región anterior del tórax a derecha, adyacente al catéter central.
Impresión: Fibrosis pulmonar. Extensos focos de condensación bilateral. Aumento de calibre de la arteria pulmonar. Hernia hiatal.